TOMOGRAFÍA COMPUTADA DE TÓRAX
HALLAZGOS: Árbol tráqueo-bronquial principal permeable. Pulmones adecuadamente insuflados, sin imágenes de condensación. Disminución de volumen pulmonar, bronquiectasias algo irregulares, afectando el lóbulo medio, língula y segmentos basales de ambos lóbulos. En segmentos basales posteriores de los lóbulos inferiores, se observan áreas de panalización. Áreas de engrosamiento intralobulillar de predominio periférico, bilateral, asociado a bronquiolectasias por tracción. No se observa derrame pleural. Linfonodos mediastínicos menores de 10 mm. Corazón de tamaño normal. Grandes vasos mediastínicos de trayecto y calibre normal.
IMPRESIÓN DIAGNÓSTICA: Bronquiectasias de lóbulos medio, língula y segmentos bibasales, con algunos elementos de fibrosis.